Tomografía computada de tórax

Descripción de hallazgos:
Arbol tráqueo bronquial principal permeable. Adenopatía hiliar derecha de 14 mm. de diámetro. Las estructuras vasculares mediastínicas se observan de trayecto y calibre normal. Calcificaciones parietales en arco aórtico. Cámaras cardíacas de tamaño normal. No se observa linfonodos mediastínicos aumentados de tamaño.